Informe de TC de tórax

Descripción de hallazgos:
Vía aérea principal permeable. Tubo traqueal con extremo distal a 22 mm de la carina. Atelectasia de gran parte de los lóbulos inferiores. No se observa condensaciones ni nódulos de aspecto sospechoso. No se observa derrame pleural. Grandes vasos mediastínicos permeables. Discreta dilatación del tronco arteria pulmonar, mide 31 mm. Corazón de tamaño normal, no se observa derrame pericárdico. No se observa adenopatías. Sonda enteral avanzada a estómago. Catéter yugular derecho con extremo distal en vena cava superior. No se observa lesiones óseas destructivas.

Impresión:
Atelectasia de lóbulos inferiores.